Tomografía computada de tórax

Hallazgos:
Árbol traqueo bronquial principal permeable. Nódulo de 12 mm en segmento apico posterior del lóbulo superior izquierdo, adyacente a la pleura mediastínica que no ha variado significativamente al comparar con estudio previo. Nódulo de 5 mm en la língula subpleural y nódulo de 12 mm basal medial del lóbulo inferior izquierdo, ambos permanecen estables al comparar con estudio previo. No observo aparición de nuevos nódulos pulmonares. Respecto a estudio previo persisten opacidades reticulares y disminución de volumen en lóbulo superior derecho, que probablemente correspondan a secuelas de neumonitis actínica, sin variaciones. Persiste adenopatía en pared aórtica de 12 mm de diámetro menor, sin variación significativa respecto a control previo disponible. No observo aparición de nuevas adenopatías mediastínicas. Aorta y arteria pulmonar de calibre normal. Corazón de tamaño normal. No observo derrame ni calcificaciones en el pericardio. Aumento de calibre del tronco de la arteria pulmonar, que alcanza 33 mm de diámetro, observando adecuada permeabilidad tanto en sus ramas principales como hasta el nivel segmentario. No observo derrame pericárdico. Reservorio de quimioterapia en pared torácica superior izquierda, con extremo distal de catéter a nivel de la vena cava superior.

Impresión:
Control de Ca de mama, con presencia de nódulos pulmonares los cuales no han variado significativamente respeto al control previo disponible. Adenopatía mediastínica, sin variación significativa. Signos de hipertensión pulmonar. Secuelas de neumonitis actínica en lóbulo superior derecho.